Hallazgos:
Vía aérea principal permeable. No se observa focos de condensación ni nódulos sospechosos. Pequeños nódulos subpleurales derechos de hasta 3 mm con aspecto de linfonodos intrapulmonares (imágenes 110, 157 y 238). Leve enfisema centroacinar y paraseptal. Superficies pleurales y pericardio sin alteraciones. Corazón de tamaño normal. Grandes vasos mediastínicos permeables y de calibre normal. Pequeñas placas calcificadas parietales en el arco aórtico. No se observa adenopatías mediastínicas. Tampoco se identifica lesiones óseas de aspecto agresivo. Hemangioma del cuerpo vertebral T7. Cambios degenerativos multisegmentarios de la columna dorsal con leve acuñamiento anterior del cuerpo vertebral T8.

Impresión diagnóstica:
Leve enfisema pulmonar. Leve ateromatosis aórtica.